Informe de TC de tórax
Descripción de hallazgos: Tráquea y bronquios permeables. Enfisema pulmonar centrolobulillar moderado. Dilatación bronquial cilíndrica en segmentos posterior del lóbulo superior derecho, lóbulo medio y segmento superior y posterior de los lóbulos inferiores. Engrosamiento bronquial bilateral. En ambos pulmones se observan algunas opacidades nodulares centrolobulillares, algunos con morfología en árbol de brote, asociado a engrosamiento bronquial, que sugieren cambios inflamatorios - infecciosos de la vía aérea distal. Bandas lineales que corresponden a atelectasia subsegmentaria o a lesiones cicatriciales en las regiones basales de ambos lóbulos superiores. Grandes vasos de calibre normal. Placas calcificadas parietales aórticas y de arterias coronarias. Corazón de tamaño normal. Linfonodos mediastínicos sin alteraciones.
Impresión diagnóstica: · Moderado enfisema pulmonar. · Bronquiectasias bilaterales. · Hallazgos de compromiso inflamatorio-infeccioso de la vía aérea distal subyacente. · Arterioesclerosis aórtica y de arterias coronarias.